Informe de TC de tórax
Hallazgos: Árbol traqueobronquial principal permeable. No se observa focos de condensación ni nódulos pulmonares de aspecto sospechoso. Pleura y pericardio sin alteraciones. Grandes vasos mediastínicos de calibre normal. Ateromatosis aórtica y de vasos supraaórticos. Pequeño calibre de la vena yugular interna derecha, puede estar dado por secuelas de trombosis. Corazón de tamaño normal. Calcificaciones coronarias. Stent en arteria CD. No se observan linfonodos mediastínicos aumentados de tamaño. No se identifican lesiones óseas de aspecto agresivo. Cambio degenerativo de columna dorsal. Nódulo tiroideo izquierdo de 8 mm. Nódulo ovalado con densidad de tejido adiposo en el músculo subescapular derecho, de 37 mm.
Impresión: Examen sin evidencia de diseminación de primario conocido. Nódulo tiroideo izquierdo. Ateromatosis aórtica, coronaria y de vasos supraaórticos. Lesión de estirpe lipomatosa subescapular derecha.